Hallazgos:
Examen limitado por marcado artefacto de movimiento respiratorio a los lóbulos inferiores. Buena opacificación de la arteria pulmonar y sus ramas. No se observa defectos de llene sugerentes de trombos en sus ramas principales. Tronco de arteria pulmonar de 25 mm de diámetro. Corazón aumentado de tamaño a expensas de la aurícula izquierda. Relación VD/VI < 1. La vena yugular interna derecha no se representa, lo que, asociado a la presencia de colaterales venosas en la pared toracoabdominal derecha sugiere trombosis crónica. Calcificaciones supraaórticas, aórticas, en anillo mitral y coronarias. Stent en arterias coronarias DA y circunfleja. No se observa linfonodos mediastínicos aumentados de tamaño. No se observa derrame pleural ni pericárdico. Árbol traqueo-bronquial principal permeable. Pulmones hipoinsuflados, sin imágenes de condensación ni nódulos. Acuñamiento de cuerpo vertebral de T6, con erosión de las plataformas vertebrales de T6 y T7 y aumento volumen de las partes blandas adyacentes. Catéter central derecho con extremo distal en vena cava superior. Aumento de tamaño la glándula tiroides, con un nódulo a derecha que se insinúa al mediastino superior.

Impresión:
Sin evidencias de tromboembolismo pulmonar. Hallazgos compatibles con espondilodiscitis dorsal media. Signos de trombosis de vena yugular derecha, de aspecto crónico. Ateromatosis aórtica, supraaórtica y coronaria.